Hallazgos:
Artefacto de movimiento. Árbol tráqueo-bronquial principal permeable. Focos de condensación y atelectasia de lóbulos inferiores. Atelectasia parcial del lóbulo medio. Leve derrame pleural bilateral. No se observa neumotórax. Focos de engrosamiento pleural nodular calcificados bilaterales sin variaciones significativas respecto a examen previo. Aorta de calibre conservado, con placas de ateroma parietales parcialmente calcificadas, una de ellas en la cara inferior del arco presenta superficie irregular. Aumento de calibre del tronco de la arteria pulmonar, mide 32 mm. No se observa linfonodos mediastínicos aumentados de tamaño. Corazón de tamaño aumentado. Calcificaciones en arterias coronarias. Nódulos tiroideos derechos calcificados de hasta 6 mm. Nódulo mamario calcificado derecho de 9 mm. Catéter venoso yugular derecho con extremo en vena cava superior. Sonda enteral con extremo infradiafragmático.

Impresión:
Focos de condensación y atelectasia de lóbulos inferiores. Leve derrame pleural bilateral. Aumento de calibre de arteria pulmonar. Cardiomegalia. Ateromatosis cálcica aórtica y de arterias coronarias, placas de ateroma de alto riesgo en el arco. Placas pleurales bilaterales calcificadas sin variaciones.